INFORME DE TC DE TÓRAX

HALLAZGOS:
Árbol traqueo-bronquial principal permeable. No se observa imágenes de condensación. Nódulo de 4 mm en el segmento anterior del lóbulo superior derecho (imagen 165), ya presente en estudio previo, poligonal, adyacente a la cisura, compatible con linfonodo intrapulmonar. No se observa nódulos de morfología sospechosa. Trazas de enfisema centrolobulillar y leve paraseptal, de predominio en lóbulos superiores. Superficies pleurales y pericardio sin alteraciones. Corazón de tamaño normal. Hipertrofia concéntrica del VI sin cambios. Grandes vasos mediastínicos de trayecto y calibre normales. Placas ateroma parcialmente calcificadas en el arco aórtico. Persiste defecto de llene parcialmente recanalizado en la rama para el segmento basal anteromedial del lóbulo inferior izquierdo, con arteria segmentaria menor calibre. No se observa linfonodos mediastínicos aumentados de tamaño. Esqueleto torácico sin lesiones. Muy pequeños nódulos hipodensos tiroideos.

IMPRESIÓN:
Enfisema pulmonar. Persistencia de trombo de aspecto crónico en arteria segmentaria del LII. Resto del estudio sin cambios.